TC de tórax

Descripción de hallazgos:
Árbol traqueo-bronquial principal permeable. Áreas de retículo intralobulillar bilaterales, de predominio en las bases pulmonares, donde siguen una marcada distribución peribroncovascular, con respeto parcial de las cortezas. Se asocian a bronquiectasias y bronquiolectasias por tracción. Algunas de las bronquiectasias centrales, localizadas en lóbulos superiores, lóbulo medio y língula no se relacionan con las áreas de retículo intralobulillar. No se observa panalización. No se observa derrame pleural. Corazón levemente aumentado de tamaño. Grandes vasos mediastínicos de trayecto y calibre normales. Ateromatosis cálcica aórtica y de arterias coronarias. Adenopatías paratraqueales inferiores, subcarinales e hiliares de hasta 13 mm, algunas calcificadas en el hilio derecho. Clips metálicos de cirugía de revascularización miocárdica en el mediastino. Esqueleto torácico sin alteraciones significativas. Asas metálicas de estereotomía indemnes.

Impresión:
Enfermedad pulmonar intersticial fibrosa, de predominio peribroncovascular, con patrón no típico de UIP. Ateromatosis cálcica aórtica y de arterias coronarias.